TC de tórax

Hallazgos:
Arbol traqueobronquial principal permeable. No se observa linfonodos mediastínicos aumentados de tamaño. Arterias bronquiales dilatatadas y de trayecto tortuoso, identificandose dos dilataciones aneurismaticas que alcanzan los 6 mm aproximadamente. Se observa una arteria bronquial accesoria que nace de la arteria subclavia derecha. Dos nódulos de 5 mm en el segmento basal lateral del lóbulo inferior izquierdo. Dos nodulos de 3 mm en el segmento basal lateral del lobulo inferior izquierdo. Nodulo de 4 mm en el segmento basal posterior del lobulo inferior derecho Tronco de la arteria pulmonar de calibre normal. No se observa defectos de llene sugerentes de trombo.

Impresión:
Examen negativo para tromboembolismo pulmonar. Nodulos pulmonares de naturaleza indeterminada. Dilatación de arterias bronquiales.